Informe de TC de tórax
Hallazgos: Árbol tráqueo-bronquial principal permeable. Persisten las imágenes de vidrio esmerilado y de relleno alveolar, con leve menor densidad de estas últimas especialmente en los lóbulos inferiores. Neumotórax de escasa cuantía, sin cambios. No se observa derrame pleural. No se observa linfonodos mediastínicos aumentados de tamaño. Grandes vasos mediastínicos de trayecto y calibre normales. Corazón de tamaño normal, con escasa cantidad de líquido pericárdico. No se identifica neumomediastino en este control. Tubo traqueal a 33 mm de la carina. Tubo pleural sin cambios de posición.
Impresión diagnóstica: Leve menor compromiso pulmonar al comparar con examen previo. Escaso neumotórax derecho, con tubo de drenaje bien situado.